INFORME DE TC DE TÓRAX

HALLAZGOS:
Árbol traqueo-bronquial principal permeable. No se observan signos de enfermedad intersticial. Persiste sin cambios significativos en tamaño y densidad la opacidad nodular focal sólida peribronquiolar de 13 mm en el segmento anterior del lóbulo superior izquierdo (imagen 108). Engrosamientos pleuropulmonares apicales bilaterales inespecíficos y opacidad en banda lingular paracisural posiblemente residual, sin cambios. Ya no se identifican las densidades centrolobulillares en vidrio esmerilado en el segmento basal posterior del lóbulo inferior derecho y el tenue vidrio esmerilado. Tampoco se observa el nódulo en vidrio esmerilado en el segmento basal lateral del lóbulo inferior izquierdo. Imagen quística aérea en segmento apical del lóbulo inferior derecho de 10 mm. Superficies pleurales y pericárdica sin alteraciones. Vasos mediastínicos de calibre y trayecto normales. Placas ateromatosas calcificadas en aorta y troncos supraaórticos. Corazón de tamaño normal. Calcificaciones en el plano del anillo mitral. No se observan linfonodos mediastínicos ni hiliares aumentadas de tamaño. No se identifican lesiones infiltrativas en esqueleto torácico.

IMPRESIÓN DIAGNÓSTICA:
Opacidad nodular del lóbulo superior izquierdo de naturaleza indeterminada, sin cambios respecto a estudio previo. Puede ser de utilidad controlar con PET CT. Se han resuelto los signos de bronquiolitis del lóbulo inferior derecho así como la opacidad nodular en vidrio esmerilado del lóbulo inferior izquierdo. Ateromatosis aórtica y de troncos supraaórticos.